TC de tórax
Descripción de hallazgos: Tráquea y bronquios principales permeables. Masa de contorno irregular en glándula mamaria izquierda de 51 x 41 x 37 mm en los diámetros transverso, anteroposterior y longitudinal respectivamente. Asocia la presencia de lesiones satélites, engrosamiento del plano cutáneo, retracción del pezón y numerosas adenopatías axilares agrupadas ipsilaterales de hasta 17 mm. Numerosas nódulos pulmonares sólidos de distintitos tamaños y distribución azarosa, la mayoría de morfología lobulada e irregular. Masas pulmonares bilaterales, las de mayor tamaño en el lóbulo superior izquierdo de 61 x 35 x 21 mm en sus ejes anteroposterior, transverso y longitudinal respectivamente y otra perihiliar en el lóbulo inferior derecho de 34 x 21 x 52 mm, esta última, determina disminución del lumen bronquial y de las estructuras vasculares. Engrosamiento septal nodular e irregular con mayor compromiso en lóbulos inferiores, língula y lóbulo medio. Bandas atelectásicas bilaterales. No se observa derrame pleural. Pericardio sin alteraciones. Grandes vasos mediastínicos de calibre y trayecto conservados. Tronco de la arteria pulmonar y ramas principales permeables. Placas de ateroma calcificado en aorta y arteria subclavia izquierda. Corazón de tamaño normal. Calcificaciones en vasos coronarios. Adenopatías supraclaviculares bilaterales de predominio a izquierda de hasta13 mm. Adenopatías paratraqueal superior derecha de 11mm y en espacio prevascular. Adenopatías hiliares bilaterales, la de mayor tamaño a derecha de 16 mm. Lesión lítica en el 5° arco costal anterior derecho, de aspecto agresivo. Pequeña hernia hiatal por deslizamiento.
Impresión: Masa mamaria izquierda de aspecto neoplásico, que posiblemente corresponda a la lesión primaria. Numerosos nódulos y masas pulmonares bilaterales, adenopatías axilares, mediastínicas, hiliares, supraclaviculares y lesión lítica de aspecto agresivo en 5° arco costal anterior derecho, compatibles con implantes secundarios. Signos de linfangitis carcinomatosa. Ateromatosis aortocoronaria y de vasos supraaórticos.